Informe de TC de tórax

Hallazgos:
Insuflación pulmonar adecuada. No se observa nódulos pulmonares. No se observa derrame pleural. Las estructuras vasculares mediastínicas no presentan alteraciones. No se observa linfonodos mediastínicos aumentados de tamaño. Cámaras cardíacas de tamaño normal.